Tomografía computada de tórax

Hallazgos:
Tráquea deformada y disminuida de calibre secundaria a un bocio tiroideo difuso multinodular, de predominio izquierdo, con extensión intratorácica retrovascular. Bronquios de calibre normal, permeables. Opacidad en vidrio esmerilado de 6 mm en lóbulo superior derecho. No se han agregado otras lesiones nodulares pulmonares ni áreas de condensación. No hay evidencias de derrame pleural. Corazón de tamaño y configuración normales. Arteria pulmonar de calibre conservado. Aorta de calibre y trayecto normales, con placas de ateroma calcificadas las paredes. Tronco vasculares supraaórticos de calibre normales. Vena cava superior permeables. No se han agregado adenopatías en mediastino. Múltiples adenopatías axilares derechas de hasta 26 mm. Adenopatía retropectoral leve ipsilaterales de 9 mm. Miden en estudio previo de 20 y 5 mm respectivamente. Linfonodo calcificado en mediastino, sin cambios. Ascenso la unión esofagogástrica, con caracteres de hernia hiatal. Linfonodo periesofágico no mayores de 6 mm. No ha variado respecto del control previo. Pared tórax sin lesiones. Tejido glandular mamario denso mayor a derecha, sin cambios. No se debe han agregado lesiones óseas destructivas.

Impresión:
Control Ca de mama. Incremento de tamaño de adenopatías axilares y retropectorales derechas respecto del control previo. Pequeño nódulo en vidrio esmerilado, inespecífica en el lóbulo superior derecho. Bocio difuso con extensión intratorácica. Determina estenosis y desplazamiento traqueal, sin variación. Resto del examen sin cambios.